TC de tórax

Descripción de hallazgos:
Vía aérea principal permeable. Engrosamiento difuso de las paredes bronquiales. Trazas de enfisema pulmonar centrolobulillar. No se observa focos de condensación. Opacidad pulmonar focal retráctil en el segmento apicoposterior del lóbulo superior izquierdo, de aproximadamente 10 mm. Pequeños nódulos pulmonares calcificados bilaterales, benignos. No se observa derrame pleural. Grandes vasos mediastínicos permeables. La vena cava superior está disminuida de calibre en su segmento intracardíaco, justo antes de la desembocadura en aurícula derecha, alcanza un diámetro transverso de 3 mm. Placas de ateroma calcificadas y no calcificadas parietales aórticas. Algunas colaterales venosas en el brazo y región cervical inferior a derecha. Corazón con leve aumento de tamaño del VI. No se observa derrame pericárdico. Calcificaciones en arterias coronarias. Leve aumento de tamaño difuso de la glándula tiroides. Linfonodos mediastínicos e hiliares bilaterales de hasta 14 mm, todos calcificados. Linfonodo paracardíaco derecho de 5 mm. Pequeña hernia hiatal por deslizamiento y leve engrosamiento parietal concéntrico del esófago distal. Acuñamiento de los cuerpos vertebrales L1 y L2. Secuelas de fracturas costales izquierdas.

Impresión diagnóstica:
Opacidad pulmonar focal apical izquierda de naturaleza indeterminada, pudiera ser secuelar. Se sugiere controlar. Mínimo enfisema pulmonar. Adenopatías mediastínicas e hiliares calcificadas, posiblemente en contexto de enfermedad granulomatosa antigua. Ateromatosis aortocoronaria. Bocio difuso. Estenosis de vena cava superior. Hernia hiatal.